Hallazgos:
Árbol traqueo-bronquial principal permeable. Cambios de aspecto cicatricial en el segmento ápico-posterior del lóbulo superior izquierdo. Ya no se visualiza el foco de condensación en el segmento basal posterior del lóbulo inferior derecho. Se ha resuelto la opacidad en vidrio esmerilado en el segmento posterior del lóbulo superior derecho y han disminuido las opacidades peribroncovasculares en el segmento superior de ambos lóbulos inferiores. Han aparecido opacidades en vidrio esmerilado en el segmento ápico posterior del lóbulo superior izquierdo y en la língula y un foco de condensación en el segmento basal anterior del lóbulo inferior derecho. No se observa nódulos pulmonares mayores de 4 mm. Superficies pleurales y pericardio sin alteraciones. Corazón de tamaño normal. Grandes vasos mediastínicos de trayecto y calibre normales, permeables. No se observa linfonodos mediastínicos mayores a 10 mm. Esqueleto torácico sin lesiones traumáticas ni infiltrativas evidentes. Pequeña hernia hiatal por deslizamiento.

Impresión diagnóstica:
Focos de condensación y áreas de atenuación en vidrio esmerilado bilaterales migratorios. Considerar neumonía organizada.